Hallazgos:
Vía aérea principal permeable. Foco de vidrio esmerilado periférico con áreas de consolidación y zonas de respeto lobulillar del segmento ápicoposterior, del lóbulo superior izquierdo. Nódulo calcificado de 3 mm del segmento lateral del lóbulo medio. Pequeñas atelectasias pasivas posteriores bibasales, posiblemente por hipoventilación. No se observa derrame pleural. Corazón de tamaño normal. Pericardio sin alteraciones. Aorta y tronco pulmonar de calibre normal. Falta de representación de la vena yugular interna izquierda desde su origen, sugerente de trombosis crónica. Catéter doble lumen subclavio derecho con extremo distal en atrio derecho. No se observan linfonodos aumentado de tamaño. Nódulo hipodenso del lóbulo tiroideo izquierdo de 6 mm. Esqueleto torácico sin lesiones traumáticas ni destructivas.

Impresión diagnóstica:
Foco consolidación y vidrio esmerilado en el lóbulo superior izquierdo, posiblemente infeccioso. Trombosis de aspecto crónica de la vena yugular interna izquierda. Nódulo pulmonar derecho calcificado. Nódulo tiroideo izquierdo.